TC de tórax

Hallazgos:
Cánula de traqueostomía bien posicionada. Árbol traqueo-bronquial principal permeable, con leve engrosamiento de las paredes bronquiales. Persiste estable en tamaño el foco de condensación del segmento basal lateral del LID, el cual en control actual no presenta signos de cavitación ni nivel hidroaéreo. Las restantes opacidades nodulares no evidencian cambios significativos en su tamaño, persistiendo foco de mayor tamaño de 22 mm en el segmento superior del lóbulo inferior derecho. No se han agregado nuevos focos de condensación ni opacidades nodulares. Atelectasias subsegmentarias bibasales. No se identifica derrame pleural ni pericárdico. Corazón de tamaño normal. Grandes vasos mediastínicos de calibre conservado. Placas ateromatosas parcialmente calcificadas aórticas y de vasos supraaórticos. Arteria pulmonar presenta un diámetro de 29 mm. Permeabilidad de la ramas segmentarias de la arteria pulmonar no evaluables en este estudio no dirigido. No se identifican adenopatías mediastínicas ni hiliares. Sonda enteral cursando por esófago, con extremo distal avanzado al abdomen. Esqueleto torácico sin lesiones infiltrativas evidentes. Pequeño nódulo suprarrenal izquierdo sugerente de adenoma y lesión hipodensa de aspecto quístico cabeza pancreática sin cambios. Persiste el engrosamiento parietal de aspecto inflamatorio inespecífico de colon a nivel del ángulo esplénico, en control actual con leve mayor extensión.

Impresión:
Estabilidad en el tamaño del foco de condensación del LID, actualmente sin signos de cavitación ni nivel hidroaéreo. También se observa estabilidad de las opacidades pulmonares bilaterales, que impresionan en contexto de compromiso inflamatorio infeccioso. Resto del estudio sin variaciones significativas.